Hallazgos: Árbol traqueo-bronquial principal permeable. No se observa focos de condensación. Pequeño nódulo subpleural en el segmento posterior del lóbulo superior derecho de 3 mm (imagen 123). Nódulo completamente calcificado en el segmento ápico-posterior del lóbulo superior izquierdo de 5 mm (imagen 75), asociado a bandas cicatriciales, benigno. No se observa derrame pleural ni neumotórax. Corazón de tamaño aumentado a expensas de las aurículas. Grandes vasos mediastínicos de trayecto y calibre normales. Ateromatosis calcificada aorto-coronaria. No se observa linfonodos mediastínicos ni hiliares aumentados de tamaño. Linfonodo periesofágico derecho de 8 mm. Tiroides heterogéna, con un nódulo hipodenso de 7 mm en el lóbulo derecho. Esqueleto torácico sin evidencia de lesión ósea destructiva.
Impresión: Sin evidencia de diseminación secundaria. Cardiomegalia. Nódulo tiroideo derecho. Ateromatosis aortocoronaria.